Informe de TC de tórax

Descripción de hallazgos:
Árbol traqueo-bronquial principal permeable. Leve enfisema centrolobulillar y paraseptal, de predominio en lóbulos superiores. Leve engrosamiento septal interlobulillar en la língula, lóbulo medio y segmentos anteriores de los lóbulos inferiores, de menor densidad que en estudio previo. No se observa panal ni bronquiectasias por tracción. No se observan imágenes de condensación ni nódulos pulmonares. Superficies pleurales y pericardio sin alteraciones. Corazón de tamaño normal. Calcificaciones coronarias y en el plano valvular aórtico. Grandes vasos mediastínicos de trayecto y calibre normales. Ateromatosis cálcica del arco aórtico, vasos supraaórticos y aorta descendente. No se observa linfonodos mediastínicos aumentados de tamaño. No se identifican lesiones óseas de aspecto agresivo. Pequeña calcificación dermo-epidérmica de 5 mm pared torácica anterolateral izquierda superior, inespecífica.

Impresión:
Examen sin evidencia diseminación torácica. Leve enfisema pulmonar mínimos cambios intersticiales pulmonares bibasales. Ateromatosis aortocoronaria.